Hallazgos: Adecuado contraste de la arteria pulmonar y sus ramas, no se observaron trombos. Tronco arterial pulmonar de calibre normal. Corazón de tamaño normal, sin derrame pericárdico. Vía aérea principal permeable. Ha disminuido el vidrio esmerilado de los lóbulos superiores pero se han definido focos de condensación periféricos peribroncovasculares en los lóbulos inferiores, mayor a derecha y más pequeños en los lóbulos superiores, los focos de condensación de los lóbulos inferiores se asocian a discreta dilatación bronquial. No se observa neumotórax ni derrame pleural. Ascenso diafragmático derecho. El resto del examen sin novenos hallazgos que consignar.
Impresión: Sin evidencias de tromboembolismo pulmonar. Extensa neumonía multifocal bilateral, con aumento de las condensaciones y disminución del vidrio esmerilado.